Tomografía computada de tórax

Descripción de hallazgos:
Árbol traqueo-bronquial principal permeable. Pulmones adecuadamente insuflados, no se observa imágenes de condensación. Nódulo en vidrio esmerilado puro en el lóbulo inferior izquierdo de 6 mm (imagen 206 SE 4). Superficies pleurales y pericardio sin alteraciones. Corazón de tamaño normal. Grandes vasos mediastínicos de trayecto y calibre normales. Mínima ateromatosis aortica. No se observan linfonodos mediastínicos aumentados de tamaño. Esqueleto torácico sin lesiones.

Impresión:
Sin evidencia de diseminación torácica de primario conocido. Pequeño nódulo pulmonar subsólido, se sugiere controlar con tomografía.